TC de tórax

Descripción de hallazgos:
Árbol traqueo-bronquial principal permeable. Pulmones adecuadamente insuflados, sin imágenes de condensación ni nódulos. Atelectasias subsegmentarias bibasales. Superficies pleurales y pericardio sin alteraciones. Corazón de tamaño normal. Grandes vasos mediastínicos permeables. Adenopatías paratraqueal derecha de 8 mm, previamente de 10 mm, conglomerado adenopático paraaórtico derecho de 24 x 10 mm, sin variaciones significativas, subcarinal de 11 mm, sin variaciones. Algunos pequeños linfonodos hiliares derechos, también sin cambios. No se observa linfonodos cervicales ni supraclaviculares aumentados de tamaño. Esqueleto torácico sin evidencia de lesiones traumáticas ni destructivas.

Impresión diagnóstica:
Control de adenopatías mediastínicas e hiliares derechas; algunas de discreto menor tamaño, otras estables.